Hallazgos:
Artefacto de movimiento respiratorio, y escasa opacificación de la arteria pulmonar y sus ramas. No se observan defectos de llene en el árbol arterial pulmonar compatibles con trombos. Tronco de la arteria pulmonar de 24 mm de diámetro. Cámaras cardiacas de tamaño aumentado, con relación VD/VI < 1. Grandes vasos mediastínicos sin alteraciones. Presenta como variantes anatómicas origen aberrante de la arteria subclavia derecha en el arco aórtico con trayecto posterior al esófago y anterior a la columna vertebral, y el origen propio de la arteria carótida común derecha del arco aórtico. Se observa catéter venoso yugular izquierdo con extremo distal extravascular caudal a vena braquiocefálica izquierda. Aumento de la densidad del tejido adiposo en mediastino anterior asociado a burbujas aéreas, sin colecciones, compatible con mediastinitis localizada. No se observan linfonodos mediastínicos aumentados de tamaño. No se observa focos de condensación. Leve derrame pleural bilateral, mayor a izquierda. Atelectasias bibasales. Árbol traqueo-bronquial principal permeable. Taponamiento mucoso en bronquio para el lóbulo inferior izquierdo, el cual se observa permeable a distal. Esqueleto torácico sin lesiones traumáticas ni infiltrativas evidentes. Tubo traqueal a 10 mm de la carina. Sonda enteral avanzada hacia el estómago.

Impresión:
Examen sin evidencias de tromboembolismo pulmonar. Aumento de la densidad en mediastino anterior compatible con mediastinitis localizada. Catéter venoso izquierdo en posición anómala. Leve derrame pleural bilateral, mayor a izquierda, no visible en estudio previo. Atelectasias bibasales. Cardiomegalia.